TC de tórax
Hallazgos: Árbol traqueo-bronquial principal permeable. Pulmones adecuadamente insuflados, sin imágenes de condensación. Persisten los nódulos pulmonares bilaterales menores a 4 mm, estables respecto al examen anterior. Superficies pleurales y pericardio sin alteraciones. Corazón de tamaño normal. Calcificaciones coronarias. Grandes vasos mediastínicos de trayecto y calibre normales. Placas de ateroma calcificado en arco aórtico y troncos supraaórticos. No se observan linfonodos mediastínicos aumentados de tamaño. Cambios degenerativos dorsales multisegmentarios. Engrosamiento cutáneo difuso en la región mamaria izquierda.
Impresión: Nódulos pulmonares bilaterales, de aspecto indeterminado sin cambios significativos respeto al examen anterior. Ateromatosis aorto-coronaria.